Hallazgos:
Adecuada opacificación de la arteria pulmonar y de sus ramas principales. No se identifican defectos de llene compatibles con trombos en el árbol arterial pulmonar. Tronco de la arteria pulmonar de 25mm. Corazón de tamaño normal, con adecuada relación de las cámaras ventriculares. Resto de los vasos mediastínicos de calibre y trayecto conservado. Superficies pleurales y pericardio sin alteraciones. Vía aérea central principal permeable. Múltiples focos de opacidad en vidrio esmerilado y algunos de condensación de distribución predominante periférica y algo mayores hacia el aspecto posterior de los campos pulmonares Pequeñas adenopatías mediastínicas de hasta 11 mm, de ubicación prevascular, paratraqueales superiores e inferiores derechas e hiliares derechas. Aumento de densidad en mediastino anterior, que puede corresponder a remanente de tejido tímico. Esqueleto torácico sin lesiones agresivas evidentes.

Impresión:
Estudio sin evidencia de tromboembolismo pulmonar. Hallazgos altamente sospechosos neumonía COVID 19. Adenopatías mediastínicas e hiliares.